INFORME DE TC DE TÓRAX

HALLAZGOS:
Tráquea y bronquios fuentes permeables. Como variante anatómica existe arteria subclavia derecha aberrante. Pulmones bien insuflados. Han aumentado de tamaño los nódulos pulmonares. A modo de ejemplo el nódulo pulmonar de 12 mm observado en segmento anterior del lóbulo superior izquierdo actualmente mide 20 mm. El nódulo del segmento superior del lobulo inferior derecho que media 9 mm, actualmente mide 18 mm. Han aparecido nodulos, el de mayor tamaño de 14 mm en segmento superior del lóbulo inferior derecho. No se observa derrame pleural ni neumotórax. No se observan linfonodos mediastínicos mayores de 10 mm. Corazón de tamaño conservado. En ventana ósea en 6° cuerpo vertebral existe pequeña lesión hiperdensa de aproximadamente 10 mm sin cambios significativos con respecto a estudio previo.

IMPRESIÓN:
Control de metástasis pulmonares con aumento en número y tamaño.